TC DE TÓRAX

HALLAZGOS:
Árbol traqueo-bronquial principal permeable. Pequeño foco de vidrio esmerilado en el segmento basal lateral del lóbulo inferior derecho. Pequeño nódulo de 3 mm en lóbulo medio. No se observan imágenes de condensación ni nódulos. Superficies pleurales y pericardio sin alteraciones. Corazón de tamaño normal. Grandes vasos mediastínicos de trayecto y calibre normales. No se observan linfonodos mediastínicos aumentados de tamaño. Fractura doble de la quinta y sexta costillas derechas en su aspecto posterior y lateral, con acabalgamiento de estas últimas. Fracturas de la séptima y octava costillas en su aspecto lateral, no desplazadas.

IMPRESIÓN:
Fractura doble de la quinta y sexta costillas, y de las séptima y octava costillas derechas en su aspecto lateral. Pequeño foco de vidrio esmerilado en el lóbulo inferior derecho, que puede corresponder a pequeño foco de contusión pulmonar.